TC de tórax
Hallazgos: Árbol tráqueo bronquial permeable y calibre normal. Vasos supraaórticos de configuración habitual, permeables. Aorta ascendente levemente dilatada con diámetro máximo de hasta 4.3 cm. Arteria pulmonar de calibre aumentado a nivel del tronco hasta 3.5 cm, permeable. Se observan algunas adenopatías en ventana aorto pulmonar de hasta 15 mm aproximadamente y en el hilio derecho. Hernia hiatal con contenido gástrico y tejido adiposo. Los pulmones se observan bien expandidos observándose múltiples nódulos de bordes espiculados y lobulados, y una masa, esta última se encuentra a nivel la región hiliar izquierda, en el segmento anterior del lóbulo superior izquierdo con un diámetro máximo de 5.7 cm. Imágenes de enfisema centrolobulillar en leve a moderada cuantía en forma bilateral. Tractos fibrosos base pulmonar derecha. No observo signos de derrame pleural. Corazón se observa de tamaño conservado con sonda de marcapaso ubicada en ventrículo derecho.
Impresión diagnóstica: Imágenes compatibles con implantes secundarios bilaterales. Enfisema pulmonar. Hernia hiatal. Ateromatosis aórtica.